TC DE TÓRAX

HALLAZGOS:
Vía aérea principal permeable. Atelectasias subsegmentarias de los segmentos basales de ambos lóbulos inferiores, mayor a izquierda. Los focos de condensación previamente descritos se han resuelto. El nódulo pulmonar subpleural del segmento medial del lóbulo medio no ha variado de tamaño (imagen 64). El nódulo sólido segmento lateral del lóbulo medio, actualmente mide 3 mm. (imagen 66). Superficies pleurales y pericárdicas sin alteraciones. Se ha resuelto derrame pleural descrito previamente. Corazón de tamaño normal. No se observa derrame pericárdico. Grandes vasos mediastínicos de diámetro normal. Ateromatosis calcificada del arco aórtico. No se observan linfonodos mediastínicos o hiliares aumentados de tamaño. Hernia hiatal con ascenso de fondo gástrico, sin cambios respecto al estudio previo. Fractura con acuñamiento vertebral del cuerpo de T6 y T7, visibles en estudio previo. Aplastamiento de T6 de mayor magnitud que en estudio previo, con compromiso del muro posterior.T7 impresiona de mayor densidad que en estudio previo. Fractura antigua de la plataforma vertebral superior de T5, de similar características que en estudios previos. Secuela traumática del arco anterior cuarta y quinta costillas derechas.

IMPRESIÓN:
Fractura por aplastamiento del cuerpo vertebral T6 y T7, con mayor compromiso de T6 que en examen previo, sugerente de inestabilidad. Atelectasias bibasales. Nódulos del lóbulo medio, inespecífico. Hernia hiatal sin cambios.